Hallazgos: Se cuenta con tomografías previas para comparar. Pequeños nódulos pulmonares visualizados en exámenes previos no presentan cambios. No han aparecido otros nódulos pulmonares. Bandas lineales de aspecto atelectásico en el lóbulo inferior izquierdo. Leve derrame pleural izquierdo que no estaba presente en examen anterior. En el mediastino persiste las adenopatías sin cambios de morfología ni tamaño. Corazón de morfología y tamaño normal. Catéter de quimioterapia en vena cava.
Impresión: Nódulos pulmonares y adenopatías sin variación al comparar con estudios previos. Leve derrame pleural izquierdo asociado a bandas atelectásicas basales.